Informe de TC de tórax
Descripción de hallazgos: Árbol tráqueo-bronquial principal permeable. Pulmones hipoinsuflados. Nódulo sólido de 8 mm de diámetro en el segmento superior del lóbulo inferior izquierdo (imagen 74). Nodulo solido de 5 mm de diámetro en el segmento superior del lóbulo inferior derecho (imagen 82). Nódulo solido de 6 mm de diámetro en el segmento basal lateral del lóbulo inferior derecho (imagen 91). Grandes vasos mediastínicos de trayecto y calibre normal. Calcificaciones parietales aorticas. Corazón de tamaño normal. Imagen nodular de 16 mm en el espacio mediastinico prevascular adyacente a la aurícula derecha. Calcificaciones en arterias coronarias Pequeños ganglios hiliares y mediastínicos calcificados. No se observa derrame pleural.
Impresión diagnóstica: Nódulos pulmonares sólidos, posiblemente localizaciones secundarias. Imagen nodular en mediastino prevascular adyacente a la aurícula derecha, la que se sugiere estudiar en forma dirigida con y sin medio de contraste (pudiera corresponder solo a una prolongación de la orejuela auricular). Ateromatosis calcica aortica y coronaria